Tomografía computada de tórax

Descripción de hallazgos:
Examen técnicamente adecuado, con buena opacificación de la arteria pulmonar y sus ramas. Defecto de llene luminal central compatible con trombo de la rama de la arteria pulmonar para el segmento posterior del LSD. Imagen sugerente de defecto de llene luminal excéntrico de la rama de la arteria pulmonar para los segmentos basales del LID que disminuye el calibre del lumen en un 50%, encontrándose sus ramas permeables hacia distal. Tronco de la arteria pulmonar de 33 mm de diámetro. Cámaras cardiacas con relación VD/VI < 1. Cardiomegalia. Grandes vasos mediastínicos de trayecto normales. Ateromatosis de la aorta y ramas supraaórticas. Linfonodos paratraqueales, paraaórticos e hiliares derechos aumentado de tamaño hasta 12 mm. No se observa derrame pericárdico. Leve a moderado derrame pleural izquierdo. Sin derrame pleural derecho. Árbol traqueo-bronquial principal permeable. Pulmones con engrosamiento intersticial subpleural bilateral, sin focos de condensación. Atelectasia parcial pasiva del LII. Nódulo de 5 mm en el lóbulo superior derecho (imagen 121). Nódulo de 9 mm en la cisura mayor del pulmón derecho (imagen 145) que impresiona corresponder a un linfonodo. Esqueleto torácico sin lesiones traumáticas ni infiltrativas evidentes.

Impresión:
Tromboembolismo pulmonar agudo de la rama de la arteria pulmonar para el segmento posterior del LSD, sin signos de sobrecarga del VD. Posible trombo organizado de la rama de la arteria pulmonar para los segmentos basales del LID. Dilatación del tronco de la arteria pulmonar, lo cual puede traducir hipertensión pulmonar. Adenopatías mediastínicas e hiliares derechas. Leve a moderado derrame pleural izquierdo. Pequeño nódulo pulmonar del LSD, de naturaleza indeterminada. El engrosamiento intersticial subpleural bilateral puede deberse a hipoinsuflación o a cambios fibróticos iniciales.